Tomografía computada de tórax

Hallazgos:
Secreciones en tráquea y bronquio fuente derecho. Tubo endotraqueal bien posicionado con extremo a 45 mm de la carina. Han aparecido extensos focos de condensación que comprometen los segmentos apical y anterior del LSD y todo el LM, así como los segmentos superior, basal posterior y anteromedial del LII, siendo este último marginado por vidrio esmerilado. En todos los restantes segmentos menos comprometidos, se identifican pequeños focos de condensación y opacidades nodulares en vidrio esmerilado. Atelectasia completa del lóbulo inferior derecho. Enfisema paraseptal leve y trazas de centroacinar. Aumento del derrame pleural derecho, actualmente de leve a moderada cuantía. No se observa neumotórax. Corazón de tamaño normal. No se identifica derrame pericárdico. Calcificación del plano valvular aórtico. Grandes vasos mediastínicos de trayecto y calibre normal. Adenopatías paraaórtica, subaórtica y paratraqueales inferiores de hasta 11 mm, de aspecto reactivo. Leve disminución del edema de la pared torácica periescapular y pectoral derecha. Fractura conminuta de la clavícula derecha, sin cambios. Sonda enteral con extremo en cuerpo gástrico.

Impresión diagnóstica:
Significativa progresión del compromiso pulmonar, con extensos focos de condensación bilaterales compatibles con neumonía multifocal. Atelectasia completa del lóbulo inferior derecho. Derrame pleural derecho leve a moderado, de mayor cuantía. Leve disminución del edema de la pared torácica periescapular y pectoral derecha. Restos sin cambios significativos.